Tomografía computada de tórax

Descripción de hallazgos:
Árbol traqueo-bronquial principal permeable, con secreciones en la tráquea. No se identifica focos de condensación ni nódulos sospechosos. Atelectasia parcial del lóbulo inferior izquierdo, sin cambios. Persisten algunos nódulos centrolobulillares de predominio en los lóbulos superiores. Leve engrosamiento septal liso sin variaciones significativas. Mínimo enfisema centrolobulillar. Mínimo derrame pleural bilateral, de leve menor cuantía a izquierda respecto a estudio previo. Corazón de tamaño aumentado. Pericardio sin alteraciones. Prótesis valvular aórtica. Dilatación aneurismática de la aorta descendente sin cambios, mide 40 mm. Endoprótesis de la aorta descendente. Dilataciones aneurismáticas de la aorta descendente, la del tercio distal con leve hiperdensidad periférica con morfología en semiluna, sin variaciones significativas respecto al estudio previo. No se observa linfonodos mediastínicos mayores de 10 mm. Resto sin cambios.

Impresión:
Estudio sin evidencia de foco de condensación. Resto sin cambios.